TC DE TÓRAX

Hallazgos. Tráquea y bronquios permeables, de calibre conservado. No se identifican focos de condensación o nódulos mayores de 4 mm. Superficies pleurales normales. Aorta torácica y arteria pulmonar de calibre conservado. Corazón de tamaño normal. Linfonodos hiliares y mediastínicos sin alteraciones. Nódulo tiroideo izquierdo. Estructura ósea sin lesiones destructivas o infiltrativas.

IMPRESIÓN:
Nódulo tiroideo izquierdo, mejor caracterizable con ecotomografía. No se observan otros hallazgos.